TC DE TÓRAX
HALLAZGOS: Vía aérea principal permeable. Bronquiectasias cilíndricas aisladas en segmento anterior del lóbulo superior derecho y lóbulo medio. Tenues opacidades irregulares subpleurales en la língula, posiblemente post actínicas, que no presentan variaciones. No se observa imágenes de condensación. Persisten nódulos pulmonares bilaterales menores a 4 mm, sin cambios. No se observa nódulos pulmonares sospechosos. Superficies pleurales y pericardio sin alteraciones. Corazón de tamaño normal. Placas de ateroma calcificadas en arterias coronarias. Grandes vasos mediastínicos de trayecto y calibre normales. Placas de ateroma calcificadas en arco aórtico, aorta descendente y troncos supraaórticos. No se observa linfonodos mediastínicos aumentados de tamaño. Marcados cambios degenerativos en columna dorsal. Esqueleto torácico sin lesiones infiltrativas evidentes. Persiste engrosamiento cutáneo en región mamaria izquierda.
IMPRESIÓN DIAGNÓSTICA: Examen sin variaciones significativas.